INFORME DE TC DE TÓRAX

HALLAZGOS:
Árbol traqueo-bronquial principal permeable. No se identifica focos de condensación ni nódulos sospechosos. Atelectasias lineales en el segmento anterior del lóbulo superior derecho y en ambas bases pulmonares, sin cambios significativos. Leve derrame pleural izquierdo. No se aprecia neumotórax. Corazón de tamaño normal. Pericardio sin alteraciones. El tronco de la arteria pulmonar mide 28 mm, sin cambios respecto a estudio previo. Resto de los grandes vasos mediastínicos de trayecto y calibre normales. No se observan linfonodos mediastínicos aumentados de tamaño. Esqueleto torácico sin lesiones traumáticas ni infiltrativas evidentes. Leve espondilosis dorsal. Hernia hiatal por deslizamiento, con ascenso del fondo gástrico. Nódulo tiroideo izquierdo de 7 mm, sin cambios.

IMPRESIÓN:
Leve derrame pleural izquierdo. Atelectasias subsegmentarias de predominio basal.